Informe de TC de tórax
Hallazgos: Árbol tráqueo-bronquial principal permeable. Grandes vasos mediastínicos de trayecto y calibre normal. Pulmones bien insuflados. En el pulmón derecho se observan al menos quince nódulos de hasta 7mm en el segmento basal lateral del LID. En el pulmón izquierdo se aprecian al menos diez imágenes nodulares, la mayor de ellas de 5mm a nivel subpleural en LSI. Engrosamiento del borde lateral de la cisura mayor izquierda. Bandas atelectásicas en base pulmonar derecha. Derrame pleural bilateral leve, mayor a izquierda. No se observa linfonodos mediastínicos aumentados de tamaño. Corazón de tamaño normal. Marcapasos en pared torácica superior izquierda con extremos distales a nivel de aurícula derecha, ventrículo derecho y ventrículo izquierdo.
Impresión: Múltiples imágenes nodulares pulmonares bilaterales posiblemente metastasis.. Derrame pleural bilateral leve. .